TC de tórax

Hallazgos:
Suturas metálicas de cerclaje a nivel esternal. Cambios post quirúrgicos de revascularización miocárdica, observándose algunos clips quirúrgicos a nivel mediastínico. Árbol traqueo bronquial principal permeable. Se observa como variante anatómica nacimiento de arteria carótida común izquierda desde arteria braquiocefálica. Calcificaciones parietales a nivel de aorta y tronco supraaórticos. Grandes vasos mediastínicos de calibre y trayecto conservado. Calcificación a nivel de válvula aórtica y arterias coronarias. Cámaras cardíacas de amplitud conservada. No observo linfonodos aumentados de tamaño a nivel mediastínico ni hiliar. Se observan nódulos pulmonares en la unión del segmento superior y basal anterior del lóbulo inferior derecho y a nivel del segmento superior del lóbulo inferior izquierdo, sin variación en relación a examen previo del 21.01.09. No se observan focos de condensación pulmonar. No se observan signos de derrame pleural ni neumotórax.

Impresión:
Nódulos pulmonares de aspecto indeterminado, sin variación en relación a examen previo. Cambios post quirúrgicos de revascularización miocárdica.